Descripción de hallazgos:
Tráquea y bronquios principales permeables. Obstrucción parcial del bronquio lobar inferior derecho, del lóbar inferior izquierdo y del segmento distal del bronquio lingular inferior, los cuales presentan tapones mucosos en su interior y determinan atelectasias de los segmentos basal posterior derecho, basal posterior izquierdo y lingular inferior. Además se exhiben múltiples nódulos y focos de relleno alveolar en la totalidad de ambos lóbulos inferiores, lóbulo medio y en el segmento lingular superior. No hay engrosamiento septal. Tampoco derrame pleural bilateral. Corazón de tamaño normal. Calcificaciones coronarias izquierdas. Mínima cantidad de líquido pericárdico. El tronco de la arteria pulmonar se encuentra de calibre normal, mide 22 mm. Aorta de trayecto y calibre conservado. Linfonodos paratraqueales y cervicales inferiores aumentados de tamaño, hasta 10 mm. Acuñamiento anterior del cuerpo de de la vértebra 5 y 6 torácica.

Impresión:
Focos de condensación pulmonar multifocales, bilaterales, de predominio basal. Debe considerarse una etiología inflamatoria - infecciosa. Atelectasias bilaterales. Adenopatías cervicales inferiores y mediastínicas según lo descrito. Ateromatosis coronaria. Acuñamiento anterior del cuerpo vertebral de la quinta y sexta vértebra torácica.